Tomografía computada de tórax

Descripción de hallazgos:
Árbol traqueo-bronquial principal permeable. Pulmones adecuadamente insuflados, sin imágenes de condensación. No se observa derrame pleural. Corazón de tamaño normal. No se observa derrame pericárdico. Leve cantidad de líquido en mediastino medio a nivel subpericárdico. Grandes vasos mediastínicos de trayecto y calibre normales. Ateromatosis cálcica de la aorta. Lindonodos paratraqueales izquierdos aumentados de tamaño hasta 10 mm de diámetro menor e hiliares derechos de hasta 7 mm. Esqueleto torácico sin lesiones traumáticas o destructivas. Tiroides con una masa mal definida centrada en el lóbulo izquierdo, que contacta la faringe, sin evidencia de obstrucción. Hígado con lesiones focales sugerentes de implantes secundarios. Lesión hipovascular de 17 mm en la cola del páncreas de naturaleza indeterminada. Leve cantidad de líquido peritoneal.

Impresión:
Masa tiroidea de aspecto neoplásico. Adenopatías mediastínicas e hiliares derechas. Leve cantidad de líquido en mediastino. Lesiones focales hepáticas sugerentes de implantes secundarios.. Lesión hipovascular pancreática de naturaleza indeterminada. Leve cantidad de líquido peritoneal.